TC de tórax
Descripción de hallazgos: Árbol tráqueo-bronquial principal permeable. Persisten opacidades nodulares de 7 y 5 mm en lóbulo medio y lóbulo superior izquierdo, respectivamente. Este último a nivel del plano de la cisura. No se observa derrame pleural. Bandas parenquimatosas subpleurales en lóbulos inferiores, de aspecto inespecífico. No hay derrame pericárdico. No se observa adenopatías mediastínicas. Aorta y arteria pulmonar de calibre normal. Corazón de tamaño normal. No hay alteraciones pericárdicas.
Impresión: Pequeños nódulos de aspecto indeterminado, que han permanecido estables respecto de control previo disponible.